TC de tórax
Descripción de hallazgos: Examen con adecuada atenuación de la arteria pulmonar. Arbol traqueobronquial principal permeable. Presencia de zonas de vidrio esmerilado de distribución predominante central en el eje axial, con gradiente apicobasal y leve engrosamiento del intersticio peribroncovascular hacia las bases. Pequeños focos de relleno alveolar bibasales y en relación a la língula Corazón de tamaño normal, con un índice VD/VI <1 El tronco de la arteria pulmonar y sus ramas principales se encuentra permeables, sin defectos de llene sugerente de trombos. Grandes vasos mediastínicos de calibre y trayecto dentro de límites normales. El tronco de la arteria pulmonar mide 33 mm, la raíz de la Aorta mide 32 mm. No se observan linfonodos aumentados de tamaño No se observan lesiones óseas traumáticas ni destructivas.
Impresión diagnóstica: Estudio sin evidencia de tromboembolismo actual Imágenes en vidrio esmerilado asociado a engrosamiento del intersticio axial, de aspecto congestivo. Dilatación del tronco de la arteria pulmonar